DESCRIPCIÓN DE HALLAZGOS:
Árbol tráqueo-bronquial principal permeable. Grandes vasos mediastínicos de trayecto y calibre normal. Ateromatosis aórtica en trayectos ascendente y arco principalmete. Ateromatosis en arterias coronarias derecha e izquierda y circunfleja anterior. Se observan imágenes de opacidad en vidrio esmerilado, bilaterales en relación a zonas de declive asociado a engrosamiento septal sugerente de edema pulmonar. Múltiples linfonodos paratraqueales superiores derechos (5): el mayor de ellos de 11mm, el resto menores de 10 mm. Derrame pleural bilateral leve. Corazón de aumentado de tamaño a expensas del ventrículo izquierdo.

IMPRESIÓN DIAGNÓSTICA:
Sin hallazgos sugerentes de neumonia. Signos de edema pulmonar intersticial. Derrame pleural bilateral leve. Cardiomegalia.